TC de tórax
Hallazgos: Vía aérea principal permeable. Bronquiectasias cilíndricas en língula y lóbulos inferiores, algo mayores a izquierda, algunas con contenido endoluminal. Focos de vidrio esmerilado parcheados en los segmentos posterior del lóbulo superior derecho y en el lóbulo inferior derecho peribroncovasculares. No se observa focos de condensación. No se identifica derrame pleural. Grandes vasos del mediastino permeables y de calibre conservado. Nódulos tiroideos derechos, algunos parcialmente calcificados. Corazón de tamaño normal, no se observa derrame pericárdico. No se identificaron adenopatías. Sonda enteral avanzada a abdomen. Sin lesiones óseas de carácter agresivo.
Impresión diagnóstica: Focos de vidrio esmerilado en el pulmón derecho, de aspecto inflamatorio. Considerar aspiración. Bronquiectasias bilaterales. Nódulo tiroideo derecho.